ANTECEDENTES: Cáncer de colon etapa IV en quimioterapia. Se compara con examen del 11/11/2019 HALLAZOGS: Árbol traqueo-bronquial principal permeable. No se observa focos de condensación, tampoco nódulos sospechosos. Pequeños nódulos basales izquierdos que no han variado desde 2014. Persisten algunas atelectasias subsegmentarias en ambas bases, lóbulo medio y língula. No se observa derrame pleural. Corazón de tamaño normal. Calcificaciones coronarias, en la válvula mitral y en los velos de la válvula aórtica. Grandes vasos mediastínicos de calibre y trayecto conservados, algunas placas ateromatosas calcificadas en la aorta. Signos de trombosis venosa crónica yugular interna derecha, sin cambios. No se observa adenopatías mediastínicas. Reservorio de quimioterapia pectoral derecho con extremo distal del catéter en vena cava superior. Esqueleto torácico sin evidencia de lesiones traumáticas ni destructivas. Cambios degenerativos en columna dorsolumbar.
IMPRESIÓN: Examen sin evidencias de diseminación torácica de primario conocido. Ateromatosis aortocoronaria.